INFORME DE TC DE TÓRAX
DESCRIPCIÓN DE HALLAZGOS: Tráquea y bronquios fuentes permeables, con algunas secreciones en el lumen. Engrosamiento bilateral de las paredes bronquiales, especialmente en los lóbulos inferiores y a izquierda. Condensación y atelectasia parcial de los lóbulos inferiroes, algo mayor a izquierda. Leve derrame pleural bilateral. Pequeña calcificación pleural derecha, inespecífica. No se observa neumotórax. Grandes vasos mediastínicos de calibre conservado, con extensas placas mixtas de ateroma aórticas y en troncos supraaórticos. Corazón de tamaño conservado. Calcificaciones en arterias coronarias. Algunos linfonodos mediastínicos menores de 10 mm. Catéter venoso yugular derecho con extremo en vena cava superior.
IMPRESIÓN DIAGNÓSTICA: Condensación y atelectasia parcial de los lóbulos inferiores. Leve derrame pleural bilateral. Ateromatosis aórtica, de troncos supraaórticos y de arterias coronarias.